TC DE TÓRAX

HALLAZGOS:
Examen técnicamente adecuado, con buena opacificación de la arteria pulmonar y sus ramas. No se observan defectos de llene en el árbol arterial pulmonar compatibles con trombos. Tronco de la arteria pulmonar de 26 mm de diámetro. Cámaras cardiacas de tamaño conservado, con relación VD/VI < 1. Grandes vasos mediastínicos sin alteraciones. Ateromatosis con placas calcificadas de la aorta, arterias supra-aórticas y coronarias. No se observan linfonodos mediastínicos aumentados de tamaño. Superficies pleurales y pericardio sin alteraciones. Árbol traqueo-bronquial principal permeable. Pulmones adecuadamente insuflados, sin imágenes de condensación ni nódulos. Incidentalmente se observan quistes renales bilaterales, los mayores miden 73 mm a derecha y 53 mm a izquierda. Además se observa una imagen hipodensa de aspecto quístico en el segmento VIII del hígado, que mide 50 mm Esqueleto torácico sin lesiones.

IMPRESIÓN:
Examen sin evidencias de tromboembolismo pulmonar. Ateromatosis de la aorta, arterias supra-aórticas y coronarias. Quistes renales bilaterales. Imagen de aspecto quístico en el segmento VIII del hígado.